TOMOGRAFÍA COMPUTADA DE TÓRAX

HALLAZGOS:
No se observan defectos de llene en el árbol arterial pulmonar compatibles con trombos. Tronco de la arteria pulmonar de 26 mm de diámetro. Cámaras cardiacas de tamaño conservado, con relación VD/VI < 1. Marcapaso con electrodo continuo, con su extremo en el ventrículo derecho. Grandes vasos mediastínicos de calibre normal. Placas ateromatosas aórticas calcificadas. No se observan linfonodos mediastínicos aumentados de tamaño. Pericardio sin alteraciones Tráquea y bronquios principales permeables. Derrame pleural moderado bilateral, asociado a atelectasia de los segmentos basales del LII, del segmento basal posterior del LID. Atelectasia subsegmentaria en la língula. No se observan nódulos mayores a 4mm. Esqueleto torácico sin lesiones traumáticas ni infiltrativas evidentes. Se observa una imagen redondeada heterogénea, calcificada de 25mm, adyacente a la cola del páncreas de aspecto indeterminado. Lesiones quísticas renales bilaterales, la mayor a derecha de 60mm. Lesión focal hepática de aspecto quístico de 13mm.

IMPRESIÓN:
Examen sin evidencias de tromboembolismo pulmonar. Derrame pleural moderado bilateral. Atelectasia de segmentos basales del LII y de segmento basal posterior del LID. Atelectasia subsegmentaria en la língula. Ateromatosis aórtica.